Hallazgos:
Vía aérea principal permeable. Traqueostomía bien situada, con escasas secreciones por sobre la traqueostomía. Algunas secreciones también en bronquio principal derecho. Ha disminuido significativamente el tamaño de los focos de condensación, persistiendo el compromiso del segmento posterior del LSI y las bandas peribronquiales bilaterales. Pequeño lóculo de derrame pleural derecho póstero- superior, de similar distribución y cuantía, mide 9mm de espesor. Corazón de tamaño normal. No se observa derrame pericárdico. Grandes vasos mediastínicos de calibre normal. Leve ateromatosis del arco y aorta descendente. Se mantienen sin variación significativa las adenopatías mediastínicas paratraqueales derechas y retrotraqueal. Edema de partes blandas de la región axilar izquierda. Sonda de alimentación avanzada al abdomen.

Impresión diagnóstica:
Disminución de los focos de condensación bilaterales. Pequeño lóculo de derrame pleural derecho, sin variación significativa. Adenopatías mediastínicas estables. Resto sin cambios.